Tomografía computada de tórax
Hallazgos: Árbol traqueo-bronquial principal permeable. Pulmones adecuadamente insuflados, sin imágenes de condensación ni nódulos. Superficies pleurales y pericardio sin alteraciones. Grandes vasos mediastínicos sin alteraciones. Linfonodos mediastínicos de tamaño normal. Corazón de tamaño normal.No hay derrame pericardico. Esqueleto torácico sin lesiones. Mínimo enfisema de partes blandas en la pared anterior de tórax, superficial al apéndice xifoides del esternón, siguiendo el trayecto de herida cortopunzante.
Impresión diagnóstica: Examen sin hallazgos significativos.